Hallazgos: Masa pulmonar hipodensa de 7.6 cm de diámetro en el eje mayor, en el lóbulo inferior izquierdo, ocupando fundamentalmente su segmento superior. Presentan amplio contacto con la pared torácica posterior en aproximadamente 11 cm de extensión y con la pared lateral de la aorta descendente. Captaci{on nodular de contraste solo en la pariferia y hacia el polo inferior. Los bronquios del segmento superior del lobulo inferior se observan amputados por esta masa. La arteria pulmonar interlobar izquierda se observa parcialmente englobada por ella. Conglomerado de adenopatías subcarinales alcanzando un diámetro máximo de 5.4 cm. . Presentan algunas calcificaciones periféricas. Adenopatías paratraqueales inferiores izquierdas y aorto pulmonares algunas de contornos mal definidos, lo que sugiere compromiso extracapsular. La de mayor tamaño mide aproximadamente 2.8 x 1,9 cm de diámetro en el eje mayor y probablemente infiltra la pared de la traquea. Linfonodos mediastínicos a derecha menores de 1 cm de diámetro. Calcificaciones parietales aórticas. Arteria pulmonar de calibre normal. Enfisema pulmonar. Opacidad focal de contornos irregulares de 1 cm de diámetro en el segmento posterior del lóbulo superior derecho. Densidades reticulares periféricas en ambos lóbulos inferior, con aspecto de fibrosis.
Impresión: Masa pulmonar del lóbulo inferior izquierdo necrosada, de aspecto neoplásico, con adenopatías mediastínicas ipsi laterales. Nódulo de contornos irregulares en el lóbulo superior derecho que puede corresponder también a lesión neoplásica. Enfisema pulmonar.